TC DE TÓRAX
HALLAZGOS: Árbol traqueo-bronquial principal permeable. No se observa focos de condensación. Pequeñas atelectasias en los aspectos más posteriores de los segmentos basales posteriores y basal lateral del LII. No se observan nódulos mayores de 4 mm. Corazón de tamaño normal. Pericardio sin alteraciones. Grandes vasos mediastínicos de trayecto y calibre normales. No se observan linfonodos mediastínicos mayores de 10 mm. Esqueleto torácico sin lesiones traumáticas ni destructivas evidentes.
IMPRESIÓN DIAGNÓSTICA: Atelectasias subsegmentarias basales izquierdas.